TC DE TÓRAX
HALLAZGOS: Árbol traqueo bronquial principal permeable. 4284900,2 Nódulo pulmonar calcificado de 6 mm en el segmento apicoposterior del lóbulo superior izquierdo, benigno y que corresponde al nódulo descrito en la radiografía de tórax. Pequeño nódulo de 4 mm en el segmento basal anterior del lóbulo inferior derecho (imagen 151). No se observa nódulos de aspecto sospechoso. Superficies pleurales y pericardio sin alteraciones. Corazón de tamaño normal. Grandes vasos mediastínicos de trayecto y calibre normales. No se observa linfonodos mediastínicos mayores de 10 mm. Esqueleto torácico sin lesiones traumáticas ni infiltrativas evidentes. Foco de enostosis en cuerpo vertebral T3.
IMPRESIÓN: Sin hallazgos de significado patológico específico.